TC de tórax

Hallazgos:
Vía aérea principal permeable. Secreciones en el lumen de la tráquea. Condensación y atelectasia de los lóbulos inferiores. Leve engrosamiento septal liso bilateral. No se observa nódulos pulmonares sospechosos. Bandas atelectásicas en língula y lóbulo medio. Derrame pleural bilateral moderado, algo mayor a izquierda, con densidad de agua y sin signos de loculación. Grandes vasos mediastínicos de calibre conservado. Calcificaciones parietales aórticas en troncos supraaórticos. Corazón aumentado de tamaño en forma global. Calcificaciones en arterias coronarias. No se observa derrame pericárdico. Linfonodos mediastínicos de tamaño normal. Esqueleto torácico sin lesiones infiltrativas. Fractura del quinto arco costal anterior derecho no desplazada, con signos de consolidación en evolución. Acentuada dilatación de la vía biliar intra y extrahepática, mide hasta 17 mm en el colédoco. Calcificaciones periféricas pequeñas hepáticas y calcificación de 14 mm en el seno renal derecho.

Impresión diagnóstica:
Condensación y atelectasia bibasales. Derrame pleural bilateral moderado. Algunos signos de edema intersticial. Cardiomegalia. Ateromatosis aortocoronaria. Fractura costal derecha. Severa dilatación de la vía biliar intra y extrahepática. Nefrolitiasis derecha.